Informe de TC de tórax

Descripción de hallazgos:
Artefacto por movimiento respiratorio, lo que degrada la calidad de imagen. Buena opacificación de la arteria pulmonar y sus ramas. Pequeños defectos de llene distales en las ramas de la arteria pulmonar izquierda, para los segmentos anteromedial y lateral del lóbulo inferior izquierdo, compatible con trombosis. Tronco de la arteria pulmonar de 23 mm de diámetro. No se observan signos de sobrecarga cardíaca. Grandes vasos mediastínicos sin alteraciones. Ateromatosis de aorta descendente. No se observan linfonodos mediastínicos aumentados de tamaño. Superficies pleurales y pericardio sin alteraciones. Árbol traqueo-bronquial principal permeable. Pulmones poco insuflados, con signos de hipoinsuflación en los segmentos posteriores. Tenue focos de vidrio esmerilado en ambos lóbulos superiores y lóbulo medio. Bandas atelectásicas en el lóbulo inferior derecho. No se observan focos de condensación ni nódulos sospechosos.

Impresión diagnóstica:
Tromboembolismo pulmonar para segmentos posteromedial y lateral del lóbulo inferior izquierdo. Focos de vidrio esmerilado en ambos lóbulos superiores y lóbulo medio que pueden ser secundarios a congestión pulmonar. Aumento de tamaño de cavidades cardiacas. Ateromatosis de la aorta descendente.